TC de tórax
Descripción de hallazgos: Tubo endotraqueal a 23 mm de la carina, con algunas secreciones por fuera de éste. Se observa progresión de las opacidades pulmonares difusas en vidrio esmerilado, y engrosamiento septal, los que son más acentuados en el pulmón derecho. . Derrame pleural bilateral de leve a moderada cuantía, mayor que en estudio previo. No se observa linfonodos mediastínicos aumentados de tamaño. Corazón aumentado de tamaño. Calcificaciones aórticas y de las arterias coronarias Grandes vasos mediastínicos de trayecto y calibre normal. Sonda esofágica que llega al estómago. Marcapaso con extremo distal de los electrodos en el ventrículo derecho. Vía venosa central derecha con extremo distal en vena cava superior. Vesícula biliar parcialmente visualizada, con litiasis. Ascitis.
Impresión diagnóstica: Progresión de las densidades pulmonares difusas en vidrio esmerilado con engrosamiento intersticial, Derrame pleural bilateral de mayor cuantía. Cardiomegalia. Ateromatosis aórtica y coronaria.